Informe de TC de tórax
Descripción de hallazgos: Vía aérea principal permeable. No se observa imágenes de condensación. Leve enfisema pulmonar paraseptal. Opacidades reticulares pulmonares bilaterales, de predominio basal y periférico, asociadas a bronquiolectasias por tracción, con algunos focos de panalización en lóbulo medio y lóbulo inferior derecho. No se observa derrame pleural. Grandes vasos mediastínicos de calibre y trayecto normales, con algunas placas de ateroma parcialmente calcificadas parietales aórticas. Corazón de tamaño normal. Calcificaciones en arterias coronarias y pequeña calcificación en plano valvular aórtico. No se observa derrame pericárdico. No se identifica linfonodos mediastínicos mayores de 10 mm. Imagen hipodensa renal izquierda de 11 mm, que puede corresponder a quiste.
Impresión: Enfermedad pulmonar intersticial con elementos de fibrosis secundaria a colagenopatía. Leve enfisema pulmonar. Ateromatosis cálcica aórtica y de arterias coronarias.